DESCRIPCIÓN DE HALLAZGOS:
Árbol traqueobronquial principal permeable. Atelectasia casi completa del lóbulo medio, sin un factor obstructivo en el árbol bronquial. Leve dilatación bronquial asociada. No se observan focos de condensación ni nódulos sospechosos. Superficies pleurales y pericardio sin alteraciones. Corazón de tamaño normal. Grandes vasos mediastínicos de trayecto y calibre normal. Arterias bronquiales de calibre conservado. No se observan signos evidentes de tromboembolismo pulmonar. El tronco de la arteria pulmonar mide 26 mm. No se observan linfonodos mediastínicos aumentados de tamaño. Estructura ósea sin lesiones destructivas o infiltrativas.

IMPRESIÓN DIAGNÓSTICA:
Atelectasia del lóbulo medio y leve dilatación bronquial asociada.